TC de tórax

Descripción de hallazgos:
Hipoinsuflación pulmonar y artefacto de movimiento respiratorio, que limita la evaluación del examen. En estas condiciones, no impresiona focos de condensación ni aparición de nuevos nódulos pulmonares. Árbol traqueobronquial principal permeable. Secreciones mucosas en el tercio superior traqueal. Nódulo pulmonar sólido de 7 mm en el segmento basal posterior del LID (imagen 174), sin cambios. Enfisema paraseptal bilateral sin cambios. Leve derrame pleural bilateral, mayor a derecha. Aorta de calibre normal. El tronco de la arteria pulmonar mide 35 mm. No han aparecido adenopatías en mediastino. Corazón de tamaño normal. Leve derrame pericárdico. Calcificaciones en arterias coronarias. Sonda enteral con extremo distal en cuerpo gástrico. Hernia hiatal con ascenso del fondo gástrico. Esqueleto óseo torácico sin lesiones de aspecto agresivo.

Impresión:
Derrame pleural bilateral leve. Signos de hipertensión pulmonar. Derrame pericárdico leve. Enfisema pulmonar. Hernia hiatal. Ateromatosis coronaria.